TOMOGRAFÍA COMPUTADA DE TÓRAX

HALLAZGOS:
Árbol tráqueo-bronquial principal permeable. Grandes vasos mediastínicos de trayecto y calibre normales. Calcificaciones en pared de Aorta, arterias coronarias y gástrica izquierda. Pulmones bien insuflados, sin imágenes de condensación. Nódulo de 4 mm en LII, estable. Nodulo subpleural de 2 mm en LID, estable. No se observa derrame pleural. No se observa linfonodos mediastínicos aumentados de tamaño. Corazón de tamaño normal. Múltiples lesiones hepáticas sólidas, hipovasculares.

IMPRESIÓN:
Nódulos pulmonares bilaterales, estables desde marzo 2011. Lesiones hepáticas sugerentes de implantes. Ateromatosis multisegmentaria.